TC DE TÓRAX
DESCRIPCIÓN DE HALLAZGOS: Examen con adecuada opacificación del arteria pulmonar y sus ramas. No se observan defectos de llene compatibles con trombos en el árbol arterial pulmonar. Tronco de la arteria pulmonar mide 27 mm. Corazón de tamaño normal. Relación VD/VI menor a 1. Grandes vasos mediastínicos sin alteraciones. No se observan linfonodos mediastínicos aumentados de tamaño. Superficie pleurales y pericardio sin alteraciones. Árbol traqueobronquial principal permeable, con algunas secreciones traqueales altas. Pulmones adecuadamente insuflados. No observo imágenes de condensación. Bandas atelectásicas bibasales. Nódulo subsólido ápico posterior izquierdo de 5 mm. No observo otros nódulos mayores de 4 mm. Esqueleto torácico sin lesiones infiltrativas evidentes. Nefrolitiasis derecha no obstructiva.
IMPRESIÓN: Examen sin evidencia de tromboembolismo pulmonar agudo. Nódulo subsólido apicoposterior izquierdo. Se sugiere control en 3 meses. Bandas atelectásicas bibasales. Nefrolitiasis derecha no obstructiva.